Hallazgos: Tráquea permeable. Atelectasia completa del lóbulo inferior izquierdo, con ocupación bronquial por contenido hipodenso. Atelectasia del segmento basal posterior del lóbulo inferior derecho. Persisten sin cambios significativos los nódulos cavitados bilaterales periféricos distribución aleatoria. Ha aparecido una lesión nodular cavitada en el segmento anterior del lóbulo superior derecho en contacto con la pleura, de 13 mm. Derrame pleural leve a derecha y moderado a izquierda. No se observa neumotórax. Grandes vasos mediastínicos de calibre conservado. Calcificaciones parietales aórticas. Corazón de tamaño normal. Extensas calcificaciones en arterias coronarias. No se observa derrame pericárdico. Tampoco se observaron adenopatías. Sonda enteral avanzada a abdomen. Catéteres centrales derechos y yugular con extremo en vena cava superior y el periférico con extremo en aurícula derecha. Secuela de fractura quinto y sexto arco costales anteriores derechos. No se observan lesiones óseas de carácter agresivo. Leve aumento de tamaño difuso de la glándula tiroides.